TC de tórax
Hallazgos: Árbol tráqueo-bronquial principal permeable. Grandes vasos mediastínicos de trayecto y calibre normal. Imágenes de relleno alveolar comprometiendo el segmento apicoposterior y lingular del lobulo superior izquierdo. Derrame pleural izquierdo de leve cuantía. Linfondos mediastinicos subcarinales y aortopulmonares aumentados de tamaño. Linfonodo paracardiaco derecho discretamente aumentado de tamaño. Linfonodos hiliares izquierdos aumentados de tamaño. Corazón de tamaño normal.
Impresión diagnóstica: Imagen compatible con neumonia del lobulo superior izquierdo. Adenopatías hiliares izquierdas y mediastinicas, posiblemente reactivas.